TC DE TÓRAX

HALLAZGOS:
Vía aérea central permeable. Pulmones parcialmente insuflados, finas opacidades subpleurales en la región posterior de lóbulos inferiores, de aspecto hipoventilatorio. No observo nódulos pulmonares sospechosos. El corazón y grandes vasos del mediastino son de calibre y trayecto normal, cambios postquirúrgicos en el esófago distal, anastomosis esofagoyeyunal sin evidencia de proliferación este nivel. No se demostró adenopatías mediastínicas ni hiliares. Las superficies pleurales, y el pericardio no muestran alteraciones. En cuanto a la estructura ósea torácica no se observan lesiones destructivas.

IMPRESIÓN:
Sin evidencia de diseminación torácica.